Tomografía computada de tórax
Hallazgos: Árbol tráqueo-bronquial principal permeable. Grandes vasos mediastínicos de trayecto y calibre normal. Arco aórtico con placas de ateroma calcificadas. Pulmones bien insuflados, sin imágenes de condensación ni nódulos. Atelectasia cicatricial en la región apical en lóbulo superior izquierdo. No se observa derrame pleural. No se observa linfonodos mediastínicos aumentados de tamaño. Corazón de tamaño normal. Aumento de tamaño de lóbulo tiroideo derecho.
Impresión: Ateromatosis calcica aórtica. Bocio derecho.